INFORME DE TC DE TÓRAX

DESCRIPCIÓN DE HALLAZGOS:
Tubo traqueal con su extremo distal a 4 cm de la carina. La tráquea y los bronquios principales se presentan permeables. Persisten múltiples focos de relleno alveolar preferentemente de distribución peri bronquial, y opacidad difusa del lóbulo inferior derecho que actualmente corresponde a aumento de la densidad en “vidrio esmerilado”, respecto a examen precedente impresiona existir menor relleno alveolar, lo que pudiera ser secundario a un mayor grado de insuflación, la mayoría de la lesiones se asocia a areas quisticas que se distribuyen en torno a los bronquios, hay varias lesiones quísticas sub pleurales de forma irregular, no evidentes en el estudio previo, las de mayor tamaño corresponden a una de 4 cm en el segmento anterior del lóbulo superior izquierdo , y 4,5 cm en el segmento basal posterior del lóbulo inferior derecho. Respecto al neumotórax derecho, ha disminuido significativamente, siendo en la actualidad de leve cuantía, no determina desplazamiento de las estructuras vasculares mediastínicas, hay un tubo de drenaje dirigido hacia el tercio superior, por la cara posterior del hemitórax derecho. Ha aparecido extenso enfisema subcutáneo de la pared torácica derecha y el cuello, de mayor magnitud en la vecindad del tubo pleural. La aorta y la arteria pulmonar mantienen calibre normal. Múltiples adenopatías mediastínicas, distribuidas en la región para traqueal inferior y subcarinal, de similar cuantía que en estudio previo. Leve derrame pleural bilateral, que ha disminuido respecto a control previo. Vía venosa central yugular interna izquierda con extremo distal en vena cava superior. Sonda enteral por esófago torácico con extremo distal dirigido hacia el estómago. Corazón de tamaño normal, ateromatosis calcificada de las arterias coronarias. Derrame pericárdico laminar.

IMPRESIÓN DIAGNÓSTICA:
Control de neumonía necrotizante, focos del relleno alveolar de distribución peribronquial, que plantea en el diagnostico diferencial a la forma broncoinvasiva de infección por aspergillus. Múltiples imágenes quísticas sub pleurales y peribronquiales que pueden corresponder a neumatoceles. Ha disminuido el neumotórax derecho. Acentuado enfisema de las partes blandas del hemitórax derecho y del cuello.